TOMOGRAFÍA COMPUTADA DE TÓRAX

HALLAZGOS:
Tronco de arteria pulmonar de calibre normal. Ramas intrapulmonares de calibre conservado, permeables, sin defectos que sugieran tromboembolismo. Aorta torácica de calibre normal, no hay dilatación de arterias bronquiales. Corazón de tamaño normal, sin signos de sobrecarga del VD. Tráquea y bronquios principales permeables, atenuación pulmonar de características normales. No hay derrame pleural, ni pericárdico.

IMPRESIÓN:
Estudio sin evidencia de tromboembolismo pulmonar.